HALLAZGOS: Examen técnicamente adecuado, con buena opacificación de la arteria pulmonar y sus ramas. No se observan defectos de llene en el árbol arterial pulmonar compatibles con trombos. Dilatación de la raíz aórtica y de su porción ascendente, que alcanza hasta 50mm de diámetro. Tronco de la arteria pulmonar de 25 mm de diámetro. Cámaras cardiacas de tamaño conservado, con relación VD/VI < 1. Grandes vasos mediastínicos sin alteraciones. No se observan linfonodos mediastínicos aumentados de tamaño. Superficies pleurales y pericardio sin alteraciones. Árbol traqueo-bronquial principal permeable. Pulmones adecuadamente insuflados, sin imágenes de condensación ni nódulos sospechosos. Esqueleto torácico sin lesiones. Incidentalmnte se observa moderada aereobilia y un defecto de llene en porta principal y su rama derecha sugerente de trombosis.
IMPRESIÓN: Examen sin evidencias de tromboembolismo pulmonar. Dilatación aneurismática de la raíz aórtica. Signos de trombosis portal asociado a moderada aerobilia.